Hallazgos: Árbol traqueo-bronquial principal permeable. Opacidades en vidrio esmerilado y condensaciones de distribución periférica, que comprometen todos los lóbulos pulmonares. Superficies pleurales y pericardio sin alteraciones. Corazón de tamaño normal. Grandes vasos mediastínicos de trayecto y calibre normales. No se observan linfonodos mediastínicos mayores a 10 mm. Esqueleto torácico sin lesiones.
Impresión diagnóstica: Hallazgos altamente sugerentes de neumonía por COVID-19.